TC de tórax

Hallazgos:
Masa en LII de aproximadamente 3 cm de diametro, asociada derrame pleural loculado y engrosamiento intersticial axial y periférico izquierdos, sin cambios significativos respecto a examen previo. Nódulos pulmonares y adenopatías mediastínicas de hasta 11mm sin cambios Grandes vasos mediastínicos de calibre conservado, permeables. Corazón de tamaño normal. Adenopatías axilares izquierdas de hasta 18 mm, sin variaciones

Impresión:
Examen sin cambios significativos respecto a control previo.